TC de tórax

Hallazgos:
Traqueostomía, con resección traqueal anterior de aproximadamente 26 mm, el cuff del tubo se encuentra ubicado este nivel. Hacia craneal, se observa una solución de continuidad posterolateral de la tráquea de 6,3 mm. Secreciones parcialmente oclusivas en la carina y en el segmento proximal del bronquio fuente izquierdo. Atelectasia casi completa de los lóbulos inferiores y parcial de la língula. Neumotórax derecho leve e izquierdo moderado. Extenso neumomediastino. Adyacente al tercio superior del esófago torácico, a la altura de origen de los troncos supraaórticos, se observa una colección mal definida rodeando el esófago, que contiene el medio contraste aportado por vía oral , sin embargo, aparentemente la solución de continuidad de éste se ubica en su cara anterior en el segmento cervical, a la altura de la solución de continuidad posterolateral de la tráquea antes descrita. Derrame pleural laminar bilateral. Sonda enteral avanzada a estómago. Enfisema de partes blandas cervical inferior y torácico. Clips metálicos y drenaje en los planos superficiales de la región cervical inferior. Grandes vasos mediastínicos permeables y de calibre normal. Calcificaciones parietales aórticas. Corazón de tamaño normal, con calcificaciones parietales, sin derrame pericárdico. Sin lesiones óseas de carácter destructivo.